TC de tórax

Descripción de hallazgos:
Traquea y bronquios principales permeables y de calibre conservado. Pequeño foco de condensación de configuración nodular en el segmento apical del lóbulo superior derecho sin cambios al comparar con estudio anterior. Extenso derrame pleural derecho loculado, con atelectasia completa del lóbulo inferior derecho, parte del lóbulo medio y también del lóbulo superior. Desviación de las estructuras del mediastino al lado contralateral. En la superficie pleural se observan áreas hiperdensas que más probablemente son secundarias a pleurodesis con talco. En hemitórax izquierdo no se observan focos de condensación ni derrame. Grandes vasos de configuración y calibre normal. Ateromatosis aórtica y de arterias coronarias. Linfonodos mediastínicos de tamaño normal. Esófago con contenido líquido en su interior y de paredes finas. En los cortes visibles del abdomen se observan signos de daño hepático crónico, hipertensión portal y ascitis. Incidentalmente se observan nódulos tiroideos derechos, el mayor de ellos de 10 mm.

Impresión diagnóstica:
Extenso derrame pleural derecho con atelectasia pasiva de gran parte del pulmón derecho y desviación del mediastino al lado contralateral. Ateromatosis aórtica y de arterias coronaria. Pequeño foco de condensación nodular en el segmento apical del lóbulo superior derecho sin variaciones.